Descripción de hallazgos: Árbol traqueo-bronquial permeable. No se observa imagen de condensación. Nódulo calcificado de 2 mm en el segmento lateral lóbulo medio, benigno. No se observa nódulos mayores de 5 mm. Reservorio de quimioterapia en pared torácica derecha, con extremo distal de catéter en vena cava superior. Corazón de tamaño normal. Grandes vasos mediastínicos de calibre y tamaño normal. No se observa linfonodos aumentados de tamaño. Esqueleto sin lesiones traumáticas ni infiltrativas.
Impresión diagnóstica: Sin evidencia de diseminación secundaria.